Hallazgos:
Árbol tráqueo bronquial principal permeable. No se observa imágenes de condensación ni nódulos mayores a 4 mm. Atelectasias subsegmentarias en ambas bases, língula, lóbulo medio. Superficies pleurales y pericardio sin alteraciones. Corazón de tamaño normal. Calcificaciones en arterias coronarias. Aneurisma del septo interauricular. Grandes vasos mediastínicos de calibre y trayecto conservado. Placa ateromatosas aórticas. Nódulo tiroideo ístimico de 25 mm y otros pequeños nódulos en ambos lóbulos tiroideos. Secuelas de fracturas antiguas del 4°, 5° y 6° arco costal anterior derecho. Elementos de osteosíntesis en la cabeza humeral derecha. Hígado de bordes romos y contornos nodulares, con prominencia de los segmentos izquierdos y el lóbulo caudado.

Impresión diagnóstica:
Ateromatosis aortocoronaria. Nódulos tiroideos. Signos de daño hepático crónico.